Descripción de hallazgos:
Arbol traqueobronquial principal permeable. Grandes vasos mediastínicos de trayecto y calibre normal. Pulmones adecuadamente insuflados sin imágenes de condensación. Se observan cuatro nódulos calcificados de hasta 15 mm en el segmento ápico-posterior del lóbulo superior izquierdo, asociado retracción y una imagen lineal de aspecto residual. Pequeño nódulo pulmonar de 2 mm en el segmento posterior del lóbulo inferior derecho. No se observan linfonodos mediastínicos aumentados de tamaño. No se observa derrame pleural ni neumotórax. Corazón de tamaño normal. No se observa derrame pericárdico.

Impresión diagnóstica:
Nódulos pulmonares calcificados de aspecto benigno. Pequeño nódulo en el lóbulo inferior derecho de características indeterminadas.